Descripción de hallazgos:
Árbol traqueo-bronquial principal permeable. Engrosamiento bronquial difuso bilateral. Extenso enfisema pulmonar centroacinar destructivo y severo paraseptal, con marcada pérdida de la arquitectura del parénquima pulmonar. Bandas parenquimatosas de aspecto atelectásico bibasales. Ha aparecido una opacidad pseudo nodular alargada de 13 mm en segmento lateral del lóbulo inferior izquierdo (imagen 257)., asociada a banda parenquimatosa. El nódulo de 7 mm descrito en el segmento lingular a izquierda, actualmente no visible por atelectasia completa de la língula inferior. Se asocia hiperinsuflación compensatoria del lóbulo inferior derecho. Los restantes pequeños nódulos pulmonares bilaterales menores de 4 mm, no han variado significativamente de tamaño. La opacidad nodular de 3 mm en el segmento superior del lóbulo inferior derecho (imagen 176) se ha hecho menos definida y de menor tamaño. No se observa derrame pleural ni pericárdico. Corazón de tamaño normal. Calcificaciones en vasos coronarios. Grandes vasos mediastínicos de calibre y trayecto normales. Tronco de la arteria pulmonar de 28 mm. Pequeñas placas ateromatosas hipodensas aórticas y en la arteria subclavia izquierda, con mínima calcificación. Linfonodos mediastínicos de hasta 10 mm y pequeñas adenopatías hiliares derechas de hasta 12 mm, que no han variado significativamente de tamaño. Esqueleto torácico sin lesiones agresivas evidentes.

Impresión diagnóstica:
Atelectasia lingular. Opacidad pseudinodular en lóbulo inferior izquierdo, de naturaleza indeterminada. Restantes nódulos pulmonares bilaterales, estables. Enfisema pulmonar destructivo. Adenopatías hiliares derechas, indeterminadas, sin cambios. Ateromatosis aórtica y de vasos coronarios.